Descripción de hallazgos: Árbol traqueo-bronquial principal permeable. Extensas áreas cicatriciales bilaterales que comprometen todos los lóbulos, con disminución de volumen cicatricial y dilatación bronquial asociada en estas mismas zonas, que tiene en distribución parcheada. el resto del parénquima pulmonar se observa hiperinsuflado disminuido de densidad y de vascularización. Escaso enfisema centrolobulillar en lobulos superiores. A nivel basal del LID se observan algunas signos de impactación mucosa. No se observan imágenes de condensación ni nódulos sospechosos mayores de 4mm. Leve engrosamiento pleural de hasta 4mm asociado a calcificaciones a nivel de segmento basal lateral del LID y la regiones apicales, de aspecto residual. No se evidencia derrame pleural. Corazón de tamaño normal. Pericardio sin alteraciones Arteria pulmonar de calibre normal alto (30 mm. de diámetro) Grandes vasos mediastínicos de trayecto y calibre normales. Linfonodos hiliares calcificados derechos. No se observan linfonodos mediastínicos aumentados de tamaño.
Impresión: Daño pulmonar crónico. Extensas cicatrices pulmonares bilaterales, con mayor probabilidad secuelas de TBC. Signos de enfermedad de la vía aérea pequeña, que impresiona en el contexto de una bronquiolitis constrictiva. Enfisema centrolobulillar leve. Engrosamiento y calcificaciones pleurales derechas de aspecto residual. Diámetro de tronco de arteria pulmonar en valor normal alto.